Tomografía computada de tórax
Hallazgos: Árbol tráqueo-bronquial principal permeable. Grandes vasos mediastínicos de trayecto y calibre normal. Corazón de tamaño normal. No se observa derrame pericárdico. Pulmones bien insuflados, sin focos de condensación. Nódulo sólido en el segmento basal posterior de 24 mm de diámetro mayor, con pequeñas cavitaciones y broncograma aéreo, que realza luego de la administración de contraste. No se observa linfonodos mediastínicos aumentados de tamaño. No se observa derrame pleural ni neumotórax
Impresión diagnóstica: Nódulo sólido pulmonar basal derecho de aspecto neoplasico. No es posible precisar si es primario pulmonar o secundario.